Hallazgos:
Árbol tráqueo-bronquial principal permeable. Grandes vasos mediastínicos de trayecto y calibre normal. No se observan focos de condensación ni nódulos pulmonares sospechosos. Bronquiectasias segmentarias y subsegmentarias cilíndricas en el segmento superior del LII. Leves engrosamientos bronquiales en el LM y língula. No se identifica derrame pleural ni pericárdico No se observan adenopatías mediastínicas Corazón de tamaño normal. Hipertrofia lipomatosa del septo interauricular. Ateromatosis calcificada aórtica y coronaria izquierda. No se observan lesiones óseas traumáticas ni destructivas. Pequeña hernia hiatal. Mastectomía izquierda. Quistes hepáticos de aspecto simple.

Impresión diagnóstica:
Leves cambios inflamatorios bronquiales. Bronquiectasias aisladas en el segmento superior del lóbulo inferior izquierdo. Ateromatosis calcificada aórtica y coronaria izquierda.